TC de tórax
Descripción de hallazgos: Tráquea y bronquios de calibre normal. Se observan algunas opacidades nodulares mal definidas peribroncovasculares bilaterales, algunos con escaso vidrio esmerilado adyacente. Los de mayor tamaño se ubican en lóbulo superior derecho y en segmentos basal posterior y superior del lóbulo inferior izquierdo, este último de hasta 12 mm. Algunos nódulos muestran localización distinta al compromiso pulmonar observado en estudios previos. No se identifican áreas de condensación. Banda atelectásica en segmento apicoposterior del lóbulo superior izquierdo asociado a obliteración bronquial y contenido mucoso. Atelectasia subsegmentaria en lóbulo inferior derecho. No se observa derrame pleural. Escaso líquido pericárdico, de menor cuantía. Corazón de tamaño normal. Grandes vasos mediastínicos de calibre y trayecto normales. Catéter venoso izquierdo con extremo distal en la unión cavo auricular. No evidencia de adenopatías mediastínicas. Esqueleto torácico sin lesiones infiltrativas ni destructivas evidentes.
Impresión: Opacidades nodulares pulmonares bilaterales de posible origen inflamatorio infeccioso. Considerar dado el contexto clínico infección por hongos. Leve derrame pericárdico. Resolución del derrame pleural izquierdo.